TC de tórax

Antecedentes:
Observación covid.

Hallazgos:
Árbol traqueobronquial principal permeable. No se identifican focos de condensación ni nódulos pulmonares sospechosos. Pequeña opacidad focal en vidrio esmerilado en el segmento basal posterior del lóbulo inferior derecho, inespecífica o que incluso pudiera ser por hipoventilación. Corazón de tamaño normal. Grandes vasos mediastínicos de calibre y trayecto conservados. Superficies pleurales y pericardio sin alteraciones. Linfonodos mediastínicos de tamaño normal. Esqueleto torácico sin lesiones agresivas evidentes.

Impresión:
Estudio sin evidencia de neumonía multifocal.